TC de tórax
Descripción de hallazgos: Árbol traqueo-bronquial principal permeable. Pulmones adecuadamente insuflados, sin imágenes de condensación. Nódulo en segmento basal lateral del lóbulo inferior derecho que mide 5 mm. Nódulo poligonal cisural izquierdo con aspecto de linfonodo. Superficies pleurales y pericardio sin alteraciones. Corazón de tamaño normal. Grandes vasos mediastínicos de trayecto y calibre normales. Tronco de la arteria pulmonar mide 28 mm. Placa de ateroma calcificado en aorta descendente. Linfonodo mediastínico subaortico que mide 10 mm. Linfonodo hiliar derecho de 11 mm. Esqueleto torácico sin lesiones traumáticas ni infiltrativas evidentes.
Impresión: Nódulo pulmonar derecho de aspecto indeterminado.